TC de tórax

Descripción de hallazgos:
Aorta de trayecto y calibre normales. Escasas placas no calcificadas en la aorta descendente. Vasos supraaórticos de calibre normal. Corazón de tamaño normal. No se observa derrame pericárdico. Pequeña calcificación nodular en el tejido adiposo epipericárdico. Tronco de la arteria pulmonar de calibre normal. No se observa linfonodos mediastínicos aumentados de tamaño. Tráquea y bronquios principales permeables. Nódulo sólido inespecífico de 5 m de diámetro en segmento lateral del lóbulo medio. Discreto aumento grosor de las paredes bronquiales.

Impresión:
Ateromatosis aórtica leve en segmento descendente. Pequeño nódulo inespecífico en el LM. Discreto aumento de grosor de las paredes bronquiales ¿tabaquismo?